Informe de TC de tórax
Hallazgos: Examen técnicamente adecuado, con buena opacificación de la arteria pulmonar y sus ramas. No se observan defectos de llene en el árbol arterial pulmonar compatibles con trombos. Tronco de la arteria pulmonar de 23 mm de diámetro. Cámaras cardiacas de tamaño conservado, con relación VD/VI < 1. Grandes vasos mediastínicos sin alteraciones. Linfonodos aortopulmonares menores de 10 mm. Derrame pleural bilateral, mayor a derecha, asociado a atelectasias pasivas bibasales. Superficies pleurales y pericardio sin alteraciones. Árbol traqueo-bronquial principal permeable. Parénquima pulmonar sin imágenes de condensación ni nódulos mayores a 3 mm. Catéter venoso central con reservorio con extremo distal en vena innominada. Cambios posquirúrgicos de hepatectomía parcial. Leve a moderada cantidad de líquido libre intraabdominal subdiafragmático derecho. Esqueleto torácico sin lesiones traumáticas ni infiltrativas evidentes.
Impresión: Examen sin evidencias de tromboembolismo pulmonar. Derrame pleural bilateral asociado a atelectasia pasiva, mayor a derecha. Líquido libre subdiafragmática derecho. Cambios posquirúrgicos de hepatectomía parcial.